Hallazgos:
Se obtuvo adecuada representación del tronco y las ramas de la arteria pulmonar, el tronco de la arteria pulmonar es de calibre normal. Adecuada permeabilidad hasta el nivel segmentario, sin imágenes endoluminales que sugieran trombo. La relación de diámetro entre ventrículo derecho y ventrículo izquierdo es menor a 1. Parénquima pulmonar muestra áreas de relleno alveolar que comprometen los segmentos basales de ambos lóbulos inferiores mayor a izquierda, con leve disminución de volumen. Derrame pleural bilateral de cuantía leve, mayor a izquierda. Gruesas bandas parenquimatosas bi basales compatibles con fenómenos atelectásicos, septos engrosados periféricos que predominan en lóbulos inferiores. Árbol traqueo bronquial principal permeable. Colección líquida retro esternal, de aproximadamente 2 cm de espesor, más probablemente en el contexto post quirúrgico. Hay un engrosamiento de las partes blandas de la región subcarinal, que pudiera estar en el contexto de contenido hemático, eventualmente controlar. No se observa neumotórax.

Impresión:
Sin evidencias de trombo embolismo pulmonar actual. Derrame pleural bilateral, condensación bi basal. Septos engrosados, probablemente reflejando algún grado de edema intersticial. Colección líquida retro esternal y en región subcarinal, probablemente post quirúrgica.